TC de tórax
Hallazgos: Árbol tráqueo-bronquial principal permeable. Grandes vasos mediastínicos de trayecto y calibre normal. Pulmones bien insuflados, sin sombras de condensación. Nódulo de 2 mm de diámetro en segmento anterior basal del lóbulo inferior derecho y otro nódulo calcificado de 2 mm de diámetro en segmento lateral basal del mismo lóbulo, ambos sin cambios respecto a examen previo. No se observa derrame pleural. No se observa linfonodos mediastínicos aumentados de tamaño. Corazón de tamaño normal.
Impresión: Nódulo calcificado de aspecto benigno. Nódulo de segmento anterior basal del lóbulo inferior derecho, de naturaleza indeterminada, sin cambios respecto a examen anterior.